Hallazgos:
Árbol traqueo-bronquial permeable. Algunas bronquiolectasias en ambas bases. No se observan focos de condensación. Nódulo en la língula, pericisural de 6 mm, de sin cambios con respecto a estudio previo. Áreas de retículo en parénquima pulmonar derecho, en zonas adyacentes a osteofitos de cuerpos vertebrales. Corazón de tamaño normal. Grandes vasos mediastínicos de trayecto y calibre normal. El tronco de la arteria pulmonar mide 24 mm. No se observan linfonodos mediastínicos mayores a 10 mm. Esqueleto torácico sin lesiones traumáticas ni destructivas.

Impresión:
Pequeño nódulo pulmonar izquierdo sin cambios.